TOMOGRAFÍA COMPUTADA DE TÓRAX
HALLAZGOS: Tráquea y bronquios permeables, de calibre conservado. Moderado derrame pleural izquierdo asociado a condensación atelectásica en el lóbulo inferior. Derrame pleural derecho leve. No se observan nódulos sospechosos. Grandes vasos y corazón sin cambios. Ascenso de un asa intestinal por la región retroesternal con anastomosis superior al remanente esofágico. Pequeña burbuja aérea adyacente al sitio de anastomosis. Escasa cantidad de líquido y gas en la región superior del asa intestinal ascendida. Estructura ósea de aspecto conservado. Planos adiposos de aspecto tomográfico normal. Persiste pequeño trayecto fistuloso en la región cervical izquierda, de menor diámetro que en estudio anterior.
IMPRESIÓN DIAGNÓSTICA: Derrame pleural bilateral mayor a izquierda asociado a condensación atelectásica en lóbulos inferiores. Ascenso de asa intestinal retroesternal con leve cantidad de líquido y gas perianastomótico.